TC de tórax
Hallazgos: Lobectomía superior derecha. Clips metalicos en el muñon del bronquio y en mediastino. Bronquiectasias quísticas y varicosas en el lobulo inferior derecho con impactación mucosa de algunos bronquios subsegmentarios. En el segmento superior del lobulo inferior derecho se observa una lesión redondeada de 2,8 cm de diámetro en el eje mayor, de pared bien definida y con centro hipodenso en rango líquido. Presenta algunas calcificaciones en la pared y en su espesor. El lumen de un bronquio subsegmentario se amputa abruptamente en relación a esta lesión. Aorta y arteria pulmonar de trayecto y calibre normal. No se observa derrame pleural. No se observa linfonodos mediastínicos aumentados de tamaño. Corazón de tamaño normal.
Impresión diagnóstica: Lobectomia superior derecha. Bronquiectasias en lobulo inferior derecho. Formación redondeada con contenido liquido en el segmento superior del lobulo inferior derecho. Puede corresponder a un broncocele.